Informe de TC de tórax

Hallazgos:
Vía aérea principal permeable, con engrosamiento de las paredes bronquiales. Derrame pleural laminar bilateral. Persiste patrón nodular pulmonar bilateral de distribución perilinfática, con compromiso principalmente peribroncovascular, de predominio en lóbulos superiores, asociado a una imagen masiforme en el segmento apicoposterior de lóbulo superior izquierdo con áreas espontáneamente hiperdensas que mide aproximadamente 36 x 24 mm y no ha variado significativamente de tamaño. También se observa otras imágenes nodulares que retraen discretamente la pleura en la periferia del lóbulo superior izquierdo, discretamente hiperdensas. Grandes vasos del mediastino de calibre conservado, con calcificaciones parietales aórticas y en troncos supraaórticos. Aumento de tamaño de la aurícula izquierda. Extensas calcificaciones coronarias. No se observa derrame pericárdico. Adenopatías mediastínicas prevasculares, subaórticas, paratraqueales inferiores bilaterales, subcarinales e hiliares derechas de hasta 16 mm, parcialmente calcificadas. Signos de gastrectomía parcial en manga. Esqueleto torácico sin lesiones destructivas.

Impresión:
Hallazgos compatibles con neumoconiosis, probablemente silicosis, con patrón de fibrosis masiva progresiva, sin variaciones significativas. Ateromatosis aortocoronaria y de troncos supraaórticos.